INFORME DE TC DE TÓRAX

HALLAZGOS:
Vía aérea principal permeable. No se observan imágenes de condensación. Algunos nódulos pulmonares periféricos izquierdos menores de 4 mm. No se observa derrame pleural. Grandes vasos mediastínicos permeables, con algunas placas de ateroma parietales calcificadas aórticas. Corazón de tamaño normal. Calcificaciones en arterias coronarias y plano valvular aórtico. Linfonodos mediastínicos menores de 10 mm. No se visualiza el lóbulo tiroideo izquierdo; el derecho y el istmo se encuentran aumentados de tamaño con algunas imágenes nodulares hipodensas. Reservorio de quimioterapia en pared torácica anterior izquierda con catéter con extremo en vena yugular izquierda.

IMPRESIÓN:
Pequeños nódulos pulmonares izquierdos de 4 mm de naturaleza indeterminada. Ateromatosis cálcica aórtica y de arterias coronarias. Bocio nodular.